TOMOGRAFÍA COMPUTADA DE TÓRAX
DESCRIPCIÓN DE HALLAZGOS: Ha aumentada en extension la condensación de lóbulo inferior derecho. No se observa cavitación. Ha aumentada discretamente el derrame pleural, alcanzando 1 cm de espesor en la base y aproximadamente 2 cm en el tercio superior. No se observa imagen categorical de loculación. Árbol tráqueo-bronquial principal permeable. Grandes vasos mediastínicos de trayecto y calibre normal. Linfonodos mediastínicos e hiliares derechos aumentados de tamaño. Corazón de tamaño normal.
IMPRESIÓN: Extensa condensación de LID Derrame pleural de leve cuantía Adenopatías hiliares y mediastínicas.